Tomografía computada de tórax

Antecedentes clínicos:
Tumor renal izquierdo, nefrectomía parcial en noviembre de 2014. Se compara con examen de mayo de 2015.

Descripción de hallazgos:
Vía aérea principal permeable. No se observan focos de condensación ni nódulos pulmonares sospechosos. Nódulos calcificados en el segmento apical de lóbulo superior derecho y basal lateral del lóbulo inferior izquierdo, benignos. No se observa derrame pleural. Grandes vasos mediastínicos permeables y de calibre normal. Corazón de tamaño normal. Linfonodos mediastínicos de tamaño normal. Linfonodo cervical inferior izquierdo sin cambios, menor de 10 mm. Esqueleto torácico sin lesiones destructivas.

Impresión diagnóstica:
Sin evidencia de diseminación secundaria.